Informe de TC de tórax

Descripción de hallazgos:
Arbol traqueobronquial permeable. Tráquea con morfología en vaina de sable Opacidades de aspecto secuelar, mal definidas, en ambos lóbulos superiores mayormente a derecha sin cambios. Extenso enfisema centrilobulillar, panacinar y bulas de distribución difusa, con discreto predominio de los lóbulos superiores. Los focos de condensación de los lóbulos inferiores se han resuelto. Han aparecido pequeños focos de condensación en el segmento basal lateral del lóbulo inferior izquierdo. No se observa derrame pleural. No se observan adenopatías mediastínicas. Corazón de tamaño normal. Aorta ascendente dilatada (4 cm). Tronco de la arteria pulmonar de calibre normal. Cambios degenerativos en columna dorsal. HALLAZGOS: Extenso enfisema pulmonar. Resolución de los focos de condensación de los lóbulos inferiores y aparición de otros focos en el segmento basal lateral del LII. Lesiones de aspecto cicatricial en lóbulo superior derecho.